Informe de TC de tórax
Hallazgos: Tráquea y bronquios principales permeables. Parénquima pulmonar expandido, de volumen y arquitectura conservados, no observo imágenes de condensación, ni compromiso intersticial. Superficies pleurales, pericardio sin alteraciones. Corazón y vasos mediastínicos de calibre y trayecto normal, no hay adenopatías mediastínicas. No se demostró lesión ósea destructiva torácica. Leve ateroma aórtico.
Impresión diagnóstica: No se demostró neoplasia primaria torácica. Leve ateromatosis.